Hallazgos:
Vía aérea central permeable. No se observan focos de condensación ni nódulos de aspecto sospechoso. Superficies pleurales y pericardio sin alteraciones. Corazón de tamaño normal. Calcificaciones en vasos coronarios. Grandes vasos mediastínicos de calibre y trayecto normales. Aorta descendente con placa de ateroma marginal no calcificada, sin cambios. No se observan linfonodos mediastínicos aumentados de tamaño. Esqueleto torácico sin lesiones destructivas evidentes.

Impresión diagnóstica:
Control de cáncer renal izquierdo, sin evidencia de diseminación torácica. Ateromatosis aortocoronaria.